Tomografía computada de tórax
Descripción de hallazgos: Árbol tráqueo-bronquial principal permeable. Engrosamiento difuso y presencia de tapones mucosos en bronquios a nivel segmentario y distal. Pulmones bien insuflados, sin imágenes de condensación ni nódulos. Moderado enfisema bilateral centrolobulillar y en menor medida paraseptal de predominio en lóbulos superiores. Atelectasias subsegmentarias bilasales. No se observa derrame pleural. Arco aórtico a derecha con inversión del nacimiento de los troncos supraórticos. No se observa linfonodos mediastínicos aumentados de tamaño. Corazón de tamaño normal.
Impresión: Enfisema pulmonar moderado, y alteración difusa de la vía aérea, en el contexto de daño por tabaco. Atelectasias subsegmentarias bibasales. Arco aórtico a derecha, en espejo.